TC de tórax
Hallazgos: Árbol respiratorio tráqueo-bronquial principal permeable. Pulmones bien insuflados. Pequeñas bandas densas apicales de aspecto fibrótico. No se observa imágenes de condensación, atelectasia ni derrames. No se observa engrosamientos pleurales. No se observa linfonodos mediastínicos mayores de 10 mm. Se observa uno prevascular de 7 mm, uno aorto pulmonar de 5 mm y algunos precarinales y paratraqueales menores de 5 mm. Silueta cardíaca de tamaño conservado. Grandes vasos permeables.
Impresión: Sin evidencia de diseminación intratoracica.